Tomografía computada de tórax
Hallazgos: Tráquea y bronquios principales permeables. No se observa focos de condensación pulmonar. Tampoco nódulos pulmonares mayores de 5 mm. Atelectasias segmentarias bibasales. Leve a moderado derrame pleural bilateral, con densidad de agua. Corazón de tamaño normal. Leve derrame pericárdico. Grandes vasos mediastínicos de trayecto y calibre normales. Adenopatías paratraqueales derechas superiores e inferiores, axilares, cervicales inferiores, hiliares derechas y subcarinales, estas últimas alcanzan un diámetro de 12 mm en su eje menor. Tiroides de tamaño normal, con pequeñas imágenes nodulares hipodensas. Esqueleto torácico sin lesiones óseas traumáticas ni de aspecto agresivo. Como variante anatómica se observa xifoides con morfología en "gancho".
Impresión: Adenopatías mediastínicas, axilares, cervicales inferiores e hiliares derechas. Leve derrame pleural bilateral y leve derrame pericárdico. Pequeños nódulos tiroideos.